Informe de TC de tórax

Hallazgos:
Árbol traqueo-bronquial principal permeable. Traqueostomía con extremo a 50 mm de la carina. No se observan imágenes de condensación ni nódulos sospechosos. Persisten los cambios aspecto cicatricial en el segmento apical del lóbulo superior derecho. Ha aparecido algunas atelectasias subsegmentarias bibasales. Dos tubos pleurales derechos con sus extremos distales ubicados en el aspecto apical y posterior del espacio pleural del lóbulo superior, sin cambios de posición. Mínimo hidroneumotórax derecho. Derrame pleural laminar izquierdo, no presente en examen previo. Corazón de tamaño normal. No se observa derrame pericárdico. Grandes vasos mediastínicos permeables, menor calibre de la vena yugular interna derecha respecto a su contralateral. Leve ateromatosis cálcica del arco aórtico. Catéter venoso central yugular izquierdo con extremo distal de la vena cava superior, sin cambio de posición. Colección hidroaérea del mediastino visceral descendente conocida, con leve menor tamaño en comparación al estudio previo, manteniendo similar extensión cefalocaudal, a modo de ejemplo, el mayor tamaño en el plano axial es de 56 x 29 mm versus 59 x 35 mm en examen previo, medido a la altura de la emergencia los troncos supraaórticos. Sonda enteral con extremo distal en el bulbo duodenal, sin cambios de posición. No se observan linfonodos mayores de 10 mm. Resolución de enfisema las partes blandas torácicas derechas. Fino trayecto hidroaéreo en las partes blandas cervicales bajas a derecha desde la piel a los planos profundos a nivel de la colección mediastínica. Esqueleto torácico sin lesión de aspecto agresivo. Aumento difuso de tamaño de la glándula tiroides. Nódulo suprarrenal derecho de 23,7 mm, compatible con mielolipoma, sin cambios.

Impresión:
Control de mediastinitis descendente, con colección hidroaérea de leve menor tamaño. Mínimo hidroneumotórax derecho. Ha aparecido derrame pleural laminar izquierdo. Bocio difuso. Resto del estudio sin cambios significativos.